Descripción de hallazgos:
Examen técnicamente regular, con adecuada opacificación de la arteria pulmonar y las ramas centrales. No se observa defectos de llene en el árbol arterial pulmonar compatibles con trombos. Tronco de la arteria pulmonar de 25 mm de diámetro. Corazón de tamaño normal. Relación VD/VI < 1. Restantes vasos mediastínicos de trayecto tortuoso, permeables. No se observa linfonodos mediastínicos aumentados de tamaño. Superficies pleurales sin alteraciones. Árbol traqueo-bronquial principal permeable. Imágenes parcheadas de relleno alveolar asociadas a vidrio esmerilado, de ubicación periférica y peribroncovascular, en ambos campos pulmonares, mayor en lóbulo superior izquierdo. Esqueleto torácico sin lesiones traumáticas ni infiltrativas evidentes. Hernia hiatal paraesofágica, con ascenso del fondo y parte del cuerpo gástrico al tórax.

Impresión:
Sin evidencias de tromboembolismo pulmonar. Compromiso alveolar multifocal bilateral que, por sus características, puede estar en contexto inflamatorio - infeccioso o corresponder a una neumonía organizada. Hernia hiatal.